Tomografía computada de tórax
Hallazgos: Tráquea y bronquios principales permeables. Opacidades focales en vidrio esmerilado de aspecto alveolar en el segmento basal lateral del lóbulo inferior izquierdo y basal posterior del lóbulo inferior derecho. Nódulos centrolobulillares en vidrio esmerilado lingulares superiores, en segmento anterior del lóbulo superior derecho y superior del lóbulo inferior izquierdo. Pequeño nódulo subsólido de 5 mm en el segmento apicoposterior del lóbulo superior izquierdo (imagen 33). Atelectasias subsegmentarias en lóbulo medio y língula. Quiste del espacio aéreo aislado en el lóbulo superior izquierdo, sin engrosamientos nodulares de su pared. Pleura y pericardio sin alteraciones. Grandes vasos mediastínicos de trayecto y calibre normales. Ateromatosis aórtica y de vasos supraaórticos. Corazón de tamaño normal, con leve hipertrofia concéntrica del ventrículo izquierdo. No se identifican linfonodos mediastínicos ni hiliares aumentados de tamaño. No se observan lesiones óseas traumáticas ni de aspecto agresivo.
Impresión diagnóstica: Escasas opacidades en vidrio esmerilado aspecto inflamatorio. Ateromatosis aórtica.